Hallazgos: Vía aérea principal permeable. Pulmones adecuadamente insuflados. Se observan algunos focos de aumento de atenuación en vidrio esmerilado periféricos, subpleurales. No se observan focos de condensación ni nódulos sospechosos. Superficies pleurales y pericárdicas sin alteraciones. No se observa linfonodos aumentados de tamaño. Aorta torácica de trayecto y calibre conservado. Ateromatosis coronaria y aórtica difusa. Leve aumento de calibre del tronco de la arteria pulmonar, mide 31 mm. Esqueleto torácico sin lesiones infiltrativas ni traumáticas. Tiroides de tamaño normal, presenta nódulo tiroideo izquierdo de 13 mm. Nódulo mamario izquierdo de 20 mm, de contornos parcialmente definidos.
Impresión: Examen sin hallazgos sugerentes de diseminación en el tórax. Nódulo mamario izquierdo. Nódulo tiroideo izquierdo.